TC de tórax

Antecedentes:
Baja de peso en estudio.

Hallazgos:
Tráquea y bronquios permeables. No se observan focos de condensación o nódulos mayores de 3 mm. Superficies pleurales normales. Aorta torácica y arteria pulmonar de calibre conservado. Placas de ateroma en la pared aórtica. Corazón de tamaño normal. No se observan adenopatías hiliares o mediastínicas. Esófago con contenido líquido en su interior, con pared de grosor normal. No se identifican adenopatías cervicales inferiores y/o axilares. Estructura ósea sin lesiones destructivas o infiltrativas.

Impresión diagnóstica:
Aterosclerosis aórtica.